Informe de TC de tórax
Hallazgos: Árbol traqueobronquial principal permeable. Pequeñas densidades lineales con calcificaciones de aspecto residual en el segmento basal posterior del lóbulo inferior derecho. No se observan imágenes de condensación ni nódulos sospechosos en el parénquima pulmonar. Superficies pleurales y pericardio sin alteraciones. Calcificaciones coronarias. Corazón de tamaño normal. Grandes vasos mediastínicos de calibre y trayecto normales. Ateromatosis cálcica aórtica leve, con pequeña placa calcificada en la aorta ascendente. No se observan linfonodos mediastínicos aumentados de tamaño. Esqueleto toráxico sin evidencia de lesiones destructivas.
Impresión: Imágenes de árbol en brote en el lóbulo inferior derecho que pueden estar en el contexto de patología infecciosa. Ateromatosis cálcica aorto-coronaria.